Informe de TC de tórax
Descripción de hallazgos: Adecuado contraste arteria pulmonar y sus ramas principales. Artefacto por movimiento respiratorio y cardíaco, que degrada la calidad estudio. No se observa defectos de llene en el árbol arterial pulmonar sugerentes de trombos. Tronco arteria pulmonar de calibre normal. Cámaras cardíacas de tamaño conservado, sin trombos, con una relación VD VI menor de 1. Leve derrame pericárdico. Aorta torácica de calibre conservado. La arteria vertebral izquierda se origina del arco aórtico, como variante anatómica. Linfonodos mediastínicos de tamaño normal. Linfonodos cervicales inferiores izquierdos de hasta 11 mm. No se observa derrame pleural. Vía aérea principal permeable. No se identifica focos de condensación ni nódulos pulmonares sospechosos. Pequeño nódulo de 2 mm en el segmento apical del lóbulo superior derecho (imagen 71). Bandas atelectásicas basales izquierdas. Hernia hiatal por deslizamiento. Quistes renales bilaterales. Esqueleto torácico sin lesiones destructivas.
Impresión diagnóstica: Sin evidencias de tromboembolismo pulmonar. Derrame pericárdico leve. Pequeñas adenopatías cervicales inferiores izquierdas, inespecíficas. Hernia hiatal. Quistes renales.